TC de tórax
Descripción de hallazgos: Laceración pulmonar que compromete principalmente el lóbulo superior derecho con formación de múltiples quistes y neumatoceles, el mayor de 8 x 11 x 6 cms, el que presenta un nivel hemático en su interior. Vidrio esmerilado y engrosamiento septal en lóbulo superior e inferior derecho, probablemente por infiltración hemática. Leve hemoneumotorax derecho, con principal componente hemático. Enfisema de las partes blandas cervicales y toráxicas derechas y dorsales bilaterales. Leve neumomediastino. Árbol traqueo-bronquial principal permeable. No se puede descartar una fístula bronco-pleural. Corazón de tamaño normal. Calcificaciones coronarias. Pericardio sin alteraciones. Grandes vasos mediastínicos de trayecto y calibre normales. No se observan linfonodos mediastínicos aumentados de tamaño. Fractura conminuta de la porción subespinosa de la escápula derecha. Fracturas de los arcos posteriores y anteriores de la segunda a la quinta costilla derecha. Fractura del arco anterior de la sexta costilla derecha.
Impresión: Laceración pulmonar derecha con formación de neumatoceles y quistes, uno de ellos con un nivel hemático. Hemoneumotórax derecho. Neumomediastino leve. Enfisema de las partes blandas cervicales, toraxicas y dorsales según lo descrito. Fracturas costales múltiples. Fractura escapular derecha.